Tomografía computada de tórax

Hallazgos:
Artefacto por movimiento cardíaco. Adecuado contraste de la arteria pulmonar y sus ramas. Dilatación y defecto de llene en rama subsegmentaria basal anterior del lóbulo inferior derecho compatible con trombo. Tronco arterial pulmonar de calibre normal. Corazón de tamaño normal, no se observa derrame pericárdico. Aorta permeable de calibre conservado. No se observa derrame pleural. Atelectasia parcial de los lóbulos inferiores. No se observa adenopatías. Nódulo hipodenso tiroideo izquierdo de 12 mm. Vía aérea principal permeable. No se observa focos de condensación. Opacidad en vidrio esmerilado periférica del segmento basal del anterior del lóbulo inferior derecho. Pequeño nódulo pulmonar sólido de 4 mm en el segmento apical del lóbulo superior izquierdo (imagen 105). Engrosamiento pleuropulmonar apical derecho, posiblemente residual. No se observa lesiones óseas traumáticas o destructivas.

Impresión diagnóstica:
Tromboembolismo pulmonar subsegmentario basal derecho de aspecto agudo, sin signos de sobrecarga ventricular derecha. Foco de vidrio esmerilado basal derecho, que puede corresponder a pequeño infarto - Hemorragia pulmonar. Nódulo tiroideo izquierdo.